Hallazgos:
Masa pulmonar del LSI, de 50 x 30 mm, sin cambios significativos respecto a examen previo. Pequeñas imágenes nodulares pulmonares sin variaciones respecto a examen previo. Opacidades reticulares y bronquiolectasias por tracción, mayores en regiones basales, en el contexto de enfermedad pulmonar intersticial. No se observa derrame pleural. Corazón de tamaño normal. Grandes vasos mediastínicos sin alteraciones. Reservorio de quimioterapia en región pectoral derecha, con catéter subclavio derecho con su extremo en vena cava superior. No se observan linfonodos mediastínicos aumentados de tamaño. Lesiones óseas osteoblástica escapular derecha y lítica del cuerpo vertebral T6, sin cambios significativos respecto a examen previo.

Impresión:
Masa pulmonar del LSI estable respecto a control previo. Lesiones óseas estables respecto a control previo. Signo de enfermedad pulmonar intersticial.